Tomografía computada de tórax

Antecedentes:
Control de tromboembolismo pulmonar. Control de neoplasia periampular. Preoperatorio. Stent biliar. Se compara con examen del 11 de agosto de 2020.

Descripción de hallazgos:
Contraste adecuado la arteria pulmonar y sus ramas, no se observan defectos de llenado compatibles con trombos. Tronco de la arteria pulmonar de calibre normal, mide 24 mm. Corazón de tamaño normal, no se observa derrame pericárdico. Aorta torácica permeable y de calibre normal. No se identifica derrame pleural. Tiroides con nódulos bilaterales. No se observaron adenopatías. Vía aérea principal permeable. Bandas atelectásicas en los lóbulos inferiores y lóbulo superior derecho. No se observa condensaciones ni nódulos pulmonares. Sin lesiones óseas de aspecto agresivo.

Impresión:
Sin evidencias de tromboembolismo pulmonar. Bocio nodular.